Tomografía computada de tórax

Hallazgos:
Árbol traqueo-bronquial principal permeable. Cambios cicatriciales de lobectomía inferior derecha. Clips quirúrgicos en mediastino e hilio a derecha. No se observa alteración a nivel del muñón. Parénquima pulmonar sin imágenes de condensación ni nódulos pulmonares sospechosos. Superficies pleurales y pericárdicas sin alteraciones. Corazón de tamaño normal. Grandes vasos mediastínicos de trayecto y calibres normales. El tronco de la arteria pulmonar mide 25mm y la aorta ascendente mide 29 mm. No se observan linfonodos mediastínicos de mayores a 10 mm. de diámetro. Esqueleto torácico sin lesiones traumáticas o destructivas.

Impresión:
Cambios postquirúrgicos de lobectomía inferior derecha. Examen sin signos de recidiva o diseminación de su primario conocido.